Tomografía computada de tórax
Descripción de hallazgos: Árbol traqueo-bronquial principal permeable. Nodulo izquierdo, paracisural de 2 mm, sin cambios en comparación a examen previo. Opacidad nodular en vidrio esmerilado basal posterior izquierdo de 3 mm y nódulo de 3 mm basal lateral, ambos sin variaciones Quistes pulmonares aislados bilaterales de hasta 15 mm. Superficies pleurales y pericardio sin alteraciones. Corazón de tamaño normal. Grandes vasos mediastínicos de trayecto y calibre normales, con algunas placas cálcicas parietales en arco aórtico. No se observan linfonodos mediastínicos aumentados de tamaño. Linfonodo calcificado en hilio derecho. Esqueleto torácico sin lesiones. Bocio difuso. Engrosamiento parietal del tercio distal del esófago, sin cambios.
Impresión diagnóstica: Pequeños nódulos pulmonares sin cambios al comparar con estudio previo. Quistes pulmonares aislados bilaterales. Bocio difuso. Engrosamiento parietal del tercio distal del esófago.